Descripción de hallazgos:
Examen técnicamente adecuado, con buena opacificación de la arteria pulmonar y sus ramas. Se observan defectos de llene central en ramas subsegmentarias bibasales de ambos segmentos posteriors y de segmento apical del lobulo superior derecho. Tronco de la arteria pulmonar de 27 mm de diámetro. La aorta ascendente mide 36 mm, presenta múltiples placas de ateroma calcificadas Cámaras cardiacas de tamaño conservado, con relación VD/VI < 1. No se observan linfonodos mediastínicos aumentados de tamaño. Superficies pleurales y pericardio sin alteraciones. Árbol traqueo-bronquial principal permeable. Pulmones adecuadamente insuflados. No se observan cambios signicativos en los pequeños nódulos pulmonares y opacidades subpleurales con respecto a examen previo. Esqueleto torácico sin lesiones traumáticas ni infiltrativas evidentes. Cambios degenerativos de segmentos de columna torácica. Resto del estudio de abdomen sin cambios significativos respecto a estudio previo.

Impresión diagnóstica:
Signos de tromboembolismo pulmonar, sin signos de sobrecarga ventricular ni hipertensión pulmonar. Pequeños nódulos pulmonares, sin cambios. Ateromatosis cálcica aórtica.